Informe de TC de tórax

Hallazgos:
Árbol tráqueo-bronquial principal permeable. Grandes vasos mediastínicos de trayecto y calibre normal, permeables. Finas bandas atelectasicas bibasales. Pequeño foco periférico de de condensación basal posterior izquierdo. No se observa derrame pleural. Nódulo con densidad de partes blandas de 8 mm. en region preaortica, con aspecto de linfonodo, si bien plantea diagnostico diferencial con un pequeño timoma. Corazón de tamaño normal. Nódulo infratiroideo de 15 mm.

Impresión:
Pequeño linfonodo o timoma preaortico. Nódulo tiroideo. Bandas atelectasicas bibasales.